TC de tórax

Descripción de hallazgos:
Vía aérea principal permeable. Derrame pleural derecho moderado. No se observan loculaciones ni engrosamiento pleural evidente. Atelectasia pasiva secundaria a derrame en el LID. Se ha resuelto el derrame pleural a izquierda. No se observan nódulos pulmonares mayores a 4 mm. Superficie pericárdica sin alteraciones. Corazón de tamaño normal. Grandes vasos mediastínicos de trayecto y calibre normal. El tronco de la arteria pulmonar mide 25 mm y la aorta ascendente mide 32 mm. Se observan algunas calcificaciones en la pared de arco aórtico. No se observan linfonodos mediastínicos mayores a 10 mm. Esqueleto torácico sin lesiones destructivas.

Impresión:
Derrame pleural derecho de moderada cuantía. Atelectasia pasiva pulmonar derecha asociada al derrame pleural.